Descripción de hallazgos: Examen limitado por artefacto de movimiento respiratorio y estudio adquirido en expiración. Vía aérea principal permeable, con algunas secreciones en el lumen de la tráquea. Engrosamiento bilateral de las paredes bronquiales. Opacidades en vidrio esmerilado pulmonares en ambos lóbulos inferiores de distribución en parche y pequeñas calcificaciones periféricas basales posteriores. Algunas pequeñas opacidades de relleno alveolar periféricas en el segmento posterior del lóbulo superior izquierdo y lóbulo inferior derecho. No se observa derrame pleural ni neumotórax, Grandes vasos mediastínicos impresionan de calibre conservado. Finas calcificaciones en troncos supraaórticos. Corazón globalmente aumentado de tamaño. Leve engrosamiento pericárdico. Engrosamiento parietal circunferencial del esófago torácico en el tercio proximal que se extiende desde la altura del cartílago tiroides hasta el nivel del cayado (5 cm), con obliteración del lumen, pérdida de definición de la pared y aumento de densidad del tejido adiposo circundante. Contacta con la pared posterior de la traquea, sin observarse un plano de clivaje con esta y podría estar invadida. Las estructuras vasculares impresionan no invadidas por la lesión. Hay un plano adiposo con los cuerpos vertebrales. En particular, no se observa evidentes colecciones mediastínicas delimitadas. Linfonodos mediastínicos e hiliares de tamaño conservado. Leve neumoperitoneo.
Impresión: Engrosamiento parietal neoplásico del esófago torácico. Opacidades pulmonares en vidrio esmerilado inespecíficas que podrían estar en el contexto de fenómenos de aspiración.